Tomografía computada de tórax
Hallazgos: Árbol tráqueo-bronquial principal permeable. Grandes vasos mediastínicos de trayecto y calibre normal. Aorta ascendente mide 24 mm. Aorta descendente mide 22 mm. Tronco de la arteria pulmonar mide 18 mm. Corazón de tamaño normal. Pulmones bien insuflados, sin imágenes de condensación ni nódulos. No se observa derrame pleural. No se observan linfonodos mediastínicos aumentados de tamaño. Adenopatia axilar izquierda con centro adiposo, de 12 mm.
Impresión diagnóstica: Examen sin hallazgos de diseminación secundaria en el tórax. Adenopatía axilar izquierda, de igual tamaño respecto a examen previo.